Hallazgos: Árbol tráqueo-bronquial principal permeable. Pulmones bien insuflados, sin imágenes de condensación ni nódulos sospechosos. Fenómenos hipoventilatorios bibasales y banda atelectásica basal izquierda. Imagen quística en el segmento basal anterior de LID. No se observa derrame pleural. No se observa linfonodos mediastínicos aumentados de tamaño. Corazón de tamaño normal. Pericardio sin alteraciones. Grandes vasos mediastínicos de trayecto y calibre normal. No se observan lesiones óseas traumáticas ni destructivas.
Impresión: Banda atelectásica basal izquierda. Quiste en lóbulo inferior derecho.